Tomografía computada de tórax

Hallazgos:
Vidrio esmerilado y engrosamiento del intersticio intra e interlobulillar de predominio peribroncovascular en lóbulos inferiores, simétrico, parcheado, asociado a bronquiectasias y bronquielectasias por tracción, que en su conjunto impresionan de similar cuantía que en estudio previo. No se observa panal. Se han agregado algunas opacidades en vidrio esmerilado en ápice pulmonar derecho, lóbulo medio y segmento basal lateral del lóbulo inferior izquierdo. No han aparecido focos de condensación ni nódulos sospechosos. Leve enfisema paraseptal y centrolobulillar. Vía aérea principal permeable. Leve engrosamiento parietal bronquial difuso. No se identifica derrame pleural ni neumotórax. Corazón de tamaño normal. No se observa derrame pericárdico. No se identifican adenopatías mediastínicas. Grandes vasos mediastínicos de trayecto y calibre normales. Pequeña calcificación parietal del segmento distal de la aorta torácica. Fractura reciente con aplastamiento y tenue esclerosis del cuerpo vertebral de T7. Fracturas costales de aspecto reciente de los arcos costales anteriores de la sexta, séptima y décimas costillas derechas. Fractura no reciente del arco posterior de la primera costilla izquierda. Cambios degenerativos acentuados con subluxación posterior de la articulación glenohumeral derecha. Aumento de tamaño difuso de la glándula tiroides. Cálculos en la vesícula biliar.

Impresión:
Enfermedad pulmonar difusa con patrón NSIP fibrótica, estable, Focos de vidrio esmerilado en LSD, lobulo medio y LII, que podrían estar en contexto de sobreinfección. Enfisema pulmonar. Fractura por aplastamiento del cuerpo vertebral de T7, posiblemente por osteonecrosis (Enfermedad de Kummel). Fracturas costales derechas de aspecto reciente. Bocio difuso. Colelitiasis.